Informe de TC de tórax

Hallazgos:
Tráquea y vía aérea principal permeable. Pulmones relativamente bien insuflados. Condensaciones pulmones bilaterales de los segmentos posteriores de ambos lóbulos inferiores de aspecto atelectásico asociado a la presencia de derrame pleural bilateral. No se identifican signos de neumotórax. Corazón de tamaño normal, sin derrame pericárdico. No se identifican linfonodos mediastínicos aumentados de tamaño. Arteria pulmonar de calibre en límite superior, mide 30 mm. Aorta torácica de calibre normal.

Impresión:
Opacidades pulmonares de ambos lóbulos inferiores de los aspectos posteriores, de aspecto atelectásico, asociado a derrame pleural bilateral.